Descripción de hallazgos:
Examen limitado por artefacto de movimiento respiratorio. Vía aérea central permeable. Nódulo de 4 mm en lóbulo superior derecho (imagen 94). Nódulo de 3 mm en lóbulo inferior izquierdo (imagen 202). Pequeño foco lobulillar en vidrio esmerilado del lóbulo superior derecho posiblemente inflamatorio, banda parenquimatosa en vidrio esmerilado, con aspecto de atelectasia parcial de la língula. Escaso derrame pleural bilateral, sin evidenciar realce de las hojas pleurales. Derrame pericárdico de leve cuantía. Corazón de tamaño normal, calcificación severa de la válvula aórtica, calcificación moderada de la pared del arco aórtico. No se demostró adenopatías mediastínicas. No observo lesiones óseas destructivas.

Impresión:
Nódulos pulmonares de aspecto indeterminado. Focos de aspecto inflamatorio en lóbulo superior derecho y língula. Escaso derrame pleural bilateral y derrame pericárdico. Esclerosis valvular aórtica, ateromatosis cálcica de la aorta torácica.